INFORME DE TC DE TÓRAX

DESCRIPCIÓN DE HALLAZGOS:
Arbol traqueobronquial principal permeable. Moderado derrame pleural derecho asociado a condensación con componente atelectásico del lóbulo inferior derecho. Enfisema paraseptal bilateral de predominio en lóbulos superiores. No se visualizan nódulos pulmonares mayores a 3 mm. Grandes vasos mediastínicos de calibre normal. Calcificaciones parietales aórticas y coronarias. Corazón de tamaño normal. Leve derrame pericárdico. Linfonodos mediastínicos de tamaño normal.

IMPRESIÓN DIAGNÓSTICA:
Derrame pleural derecho moderado asociado a condensación basal con componente atelectásico. Ateromatosis cálcica aórtica y coronarias.